TC de tórax

Hallazgos:
Examen limitado por artefacto de movimiento durante toda la adquisición. Árbol tráqueo-bronquial principal permeable. Tubo traqueal a 40 mm de la carina. Grandes vasos mediastínicos de trayecto y calibre normales. Pulmones sin imágenes de condensación ni nódulos mayores de 3 mm. Fenómenos atelectásicos en lóbulos inferiores. Derrame pleural laminar bilateral. No se observan linfonodos mediastínicos aumentados de tamaño. Catéter venoso subclavio izquierdo con extremo en aurícula derecha. Sonda enteral con extremo infradiafragmático. Corazón de tamaño normal. Mínimo derrame pericárdico.

Impresión:
Derrame pleural laminar bilateral y mínimo derrame pericárdico.